TC de tórax
Descripción de hallazgos: Traquea y bronquios fuentes permeables. Engrosamiento bilateral de las paredes bronquiales y fenómenos de impactación mucosa de vía aérea pequeña. No se observan focos de condenación ni nódulos mayores de 4 mm. No se observa derrame pleural. Grandes vasos mediastínicos de calibre conservado. Corazón de tamaño normal. Linfonodos mediastínicos de tamaño normal.
Impresión: signos de enfermedad de la vía aérea.